Tomografía computada de tórax
Descripción de hallazgos: Examen técnicamente adecuado, con buena opacificación de la arteria pulmonar y sus ramas. No se observa defectos de llene en el árbol arterial pulmonar compatible con trombos. El tronco de la arteria pulmonar mide 29 mm. Dilatación de cámaras izquierdas, con balonamiento apical y aumento de grosor de las paredes del VI pero adelgazamiento de la pared septal medio-apical. Leve dilatación de arterias bronquiales derechas. No se observa linfonodos mediastínicos mayores a 10 mm. Derrame pleural bilateral moderado, con densidad líquida, mayor a derecha, sin signos de loculación. Derrame pericárdico leve. Árbol traqueobronquial principal permeable. Engrosamiento liso septal interlobulillar y del intersticio peribroncovascular bilateral, asociado a opacidades nodulares en vidrio esmerilado, algo mayor en la base pulmonar derecha. No se observa focos de condensación ni nódulos sospechosos. Sin lesiones óseas de carácter agresivo.
Impresión diagnóstica: Examen sin evidencia tromboembolismo pulmonar. Derrame pleural moderado bilateral. Signos de edema pulmonar. Leve derrame pericárdico. Dilatación e hipertrofia ventricular izquierda, con posible secuela de infarto septo apical.